Hallazgos:
Vía aérea principal permeable. No se identifican imágenes de condensación ni nódulos sospechosos. Superficie pleural y pericardio sin alteraciones. Corazón de tamaño normal. Grandes vasos mediastínicos de calibre y trayecto conservados. Lesiones osteolíticas en el aspecto posterior del 7º y 10º cuerpo vertebral dorsal, la mayor de ellas mide 13 mm y que presenta compromiso del pedículo derecho. Otra lesión esclerótica de 17 mm en el manubrio esternal. Nódulos tiroideos bilaterales de hasta 9 mm. Prótesis mamarias bilaterales. En relación al tejido glandular mamario izquierdo se reconoce una masa heterogénea de 73 x 61 mm en sus ejes mayores, que impronta y comprime la prótesis contacta ampliamente el plano cutáneo. Múltiples adenopatías axilares izquierdas de hasta 28 mm, retropectorales izquierdas. No identifico adenopatías en cadenas mamarias ni mediastínicas. Linfonodos calcificados subcarinales e hiliares izquierdos.

Impresión diagnóstica:
Masa del tejido glandular mamario izquierdo de aspecto neoplásico asociado a múltiples adenopatías axilares y retropectorales ipsilaterales. Lesiones osteolíticas en esqueleto torácico de aspecto secundario. Nódulos tiroideos bilaterales.